Informe de TC de tórax
Descripción de hallazgos: Tráquea y bronquios principales permeables, de calibre normal, con leve engrosamiento parietal difuso. Leve dilatación bronquiolar bibasal. Pulmones sin condensación ni nódulos sospechosos. No se observa derrame pleural ni neumotórax. Trazas de enfisema centrolobulillar. No se observa linfonodos mediastínicos mayores de 10 mm. Corazón de tamaño normal. Sin derrame pericárdico. Calcificaciones en arterias coronarias. Grandes vasos mediastínicos de trayecto y calibre normal. Ateromatosis calcificada en aorta y vasos supraaórticos. Esqueleto torácico sin lesiones infiltrativas ni traumáticas evidentes. Discopatía degenerativa de columna dorsal
Impresión diagnóstica: Enfisema pulmonar. Ateromatosis aórtica y coronaria.